Tomografía computada de tórax

Hallazgos:
Arbol traqueo-bronquial principal permeable. Masa pulmonar de borde espiculado, de 40 mm de diámetro mayor, ubicada en el segmento ápico-posterior del LSi . Se observan varios nódulos sólidos calcificados y patrón micronodular perilinfático de predominio en lóbulos superiores . sin cambios con respecto a examen previo. No se observa derrame pleural. Corazón de tamaño normal. Grandes vasos mediastínicos de calibre y trayecto normal. Se observan placas ateromatosas calcificadas aórticas y en arterias coronarias. Calcificaciones de válvula aórtica. Linfonodos mediastínicos menores de 10 mm en el eje menor, sin cambios con respecto a examen previo. Esqueleto óseo sin alteraciones, solamente con algunos cambios degenerativos. Tiroides con lesiones hipodensas, la mayor mide 15 mm en el lóbulo tiroideo izquierdo.

Impresión:
Masa pulmonar en lóbulo superior izquierdo de aspecto neoplásico. Hallazgos compatibles con silicosis. Ateromatosis aórtica y arterias coronarias. Valvulopatía aórtica. Nódulos tiroideos.